Hallazgos: Vía aérea principal permeable. Bronquiectasias cilíndricas en el lóbulo medio y lóbulos inferiores. No se observa focos de condensación. Persiste nódulo en vidrio esmerilado en el segmento apicoposterior del lóbulo superior izquierdo de 12 mm, sin variaciones significativas. No han aparecido otros nódulos. No se observa derrame pleural. Dilatación de la aorta ascendente hasta 41 mm. Calcificaciones parietales aórticas y en troncos supraaórticos. Corazón de tamaño conservado. Calcificaciones coronarias. No se observa adenopatías mediastínicas. Esqueleto torácico sin lesiones destructivas. Nódulo hipodenso hepático de aspecto quístico de 14 mm en el segmento IV.
Impresión: Nódulo en vidrio esmerilado persistente en el lóbulo superior izquierdo. Bronquiectasias bilaterales. Dilatación de aorta ascendente. Ateromatosis aortocoronaria.